TC de tórax

Hallazgos:
Vía aérea principal permeable. Ha aparecido un nódulo sólido polilobulado de 16 mm en segmento basal lateral del lóbulo inferior izquierdo. Nódulo sólido en segmento basal lateral del lóbulo inferior derecho en control de menor tamaño que estudio previo. Atelectasias lineales en ambos lóbulos inferiores. Persisten calcificaciones, opacidades focales en vidrio esmerilado periféricas bilaterales, imágenes subpleurales que banda y bronquiolectasias por tracción en bases con disminución del retículo periférico. Bronquiectasias cilíndricas en lóbulo medio sin cambios. Superficies pleurales y pericardio sin alteraciones. Grandes vasos mediastínicos sin alteraciones. Ateromatosis aórtica, de troncos supraaórticos y coronaria. Corazón de tamaño normal. Vía venosa con extremo distal en vena cava superior. No se observan linfonodos mediastínicos mayores de 10 mm. No se observan lesiones óseas destructivas en el esqueleto torácico. Disminución de altura del cuerpo vertebral T12 y fracturas costales antiguas anteriores bilaterales. Nódulos tiroideos pequeños a izquierda.

Impresión diagnóstica:
Aparición de un nódulo sólido en el LII, sospechoso de una metástasis. Ateromatosis aórtica y coronaria. Nódulos tiroideos a izquierda. Resto del estudio sin variaciones.